Tomografía computada de tórax

Hallazgos:
Árbol tráqueo-bronquial principal permeable. Grandes vasos mediastínicos de trayecto y calibre normal. Pulmones bien insuflados con signos de enfermedad pulmonar difusa caracterizada por patrón reticular periférico de predominio basal, con elementos de fibrosis, caracterizado fundamentalmente por la presencia de bronquiolectasias y escaso panal. Además se observa enfisema paraseptal en ambos lóbulos superiores. No se observan nódulos. No se observa derrame pleural. Linfonodos mediastínicos prevasculares, pretraqueales y subcarinales de hasta 10mm. Corazón de tamaño normal.

Impresión diagnóstica:
Enfermedad pulmonar difusa con elementos de fibrosis que podría corresponder a UIP o a NSIP con componente fibroso.